Descripción de hallazgos: Árbol traqueo bronquial principal permeable. No se observa focos de condensación. Nódulos pulmonares sólidos y subsólidos y opacidades nodulares bilaterales, en número mayor a 10, el de mayor tamaño de naturaleza mixta y contornos espiculados, de 9 mm, ubicado en el segmento posterior del lóbulo superior derecho. Pequeño foco de relleno alveolar subpleural en segmento medial del lóbulo medio. Atelectasias subsegmentarias en língula y lóbulo inferior izquierdo. Tenues opacidades en vidrio esmerilado en la periferia del lóbulo superior derecho y lóbulo medio. No se observa derrame pleural ni neumotórax. Grandes vasos mediastínicos de calibre normal. Linfonodos mediastínicos de tamaño normal. Corazón de tamaño normal. No se observa derrame pericárdico.
Impresión: Nódulos y opacidades nodulares pulmonares bilaterales de naturaleza indeterminada.